Informe de TC de tórax
Hallazgos: Examen técnicamente adecuado, con buena opacificación de la arteria pulmonar y sus ramas. No se observan defectos de llene en el árbol arterial pulmonar compatibles con trombos. Tronco de la arteria pulmonar de 22 mm de diámetro. Cámaras cardiacas de tamaño conservado, con relación VD/VI < 1. Aneurisma sacular de la aorta ascendente, el cuál nace a aproximadamente 36 mm de la válvula aórtica, mide 28 x 16 x 47 mm, con cuello de 10 mm, impresiona parcialmente trombosado hacia su aspecto superior, sin evidencias de sangramiento activo. Ateromatosis cálcica aórtica. Leve aumento de linfonodos subcarinal e hiliar derecho, mide hasta 10 mm en su eje mayor. Resto de los linfonodos mediastínicos aumentados de tamaño. Superficies pleurales sin alteraciones. Leve a moderado derrame pericárdico. Árbol traqueo-bronquial principal permeable. Pulmones regularmente insuflados, con focos de condensación bibasales Pequeñas imágenes de relleno alveolar en los lóbulos superiores, con nódulos centrolobulillares e imágenes en árbol en brote, más acentuado en los segmentos ápicoposterior y anterior del lóbulo superior izquierdo. Leve enfisema paraseptal y centrolobulillar, de predominio en lóbulos superiores. Esqueleto torácico sin lesiones.
Impresión: Examen sin evidencias de tromboembolismo pulmonar. Aneurisma sacular de la aorta ascendente según lo descrito. Considerar origen micótico. Leve a moderado derrame pericárdico. Los hallazgos descritos a nivel del parénquima pulmonar impresionan corresponder a una bronquiolitis infecciosa.